TC de tórax

Hallazgos:
Tráquea y bronquios principales permeables, de calibre normal. Sin condensación, nódulos sospechosos, derrame pleural ni neumotórax. Pequeños nódulos de hasta 4 mm en el lóbulo inferior izquierdo, inespecíficos. Enfisema paraseptal leve. Leve engrosamiento del intersticio axial y periférico bilateral, asociado a muy tenue vidrio esmerilado difuso. No se observa linfonodos mediastínicos mayores de 10 mm. Corazón de tamaño normal. Sin derrame pericárdico. Grandes vasos mediastínicos de trayecto y calibre normal. Esqueleto torácico sin lesiones infiltrativas ni traumáticas evidentes.

Impresión diagnóstica:
Estudio sin evidencias de neumonía. Algunos signos de edema pulmonar.